TC de tórax
Hallazgos: Aorta torácica de calibre y trayecto conservados en todos sus segmentos. No se observa signos de disección aórtica, hematoma intramural ni úlcera perforada en los segmentos explorados. Troncos supraaórticos, tronco celíaco, arteria mesentérica superior y arterias renales permeables en su origen. Como variante normal se identifica origen común del tronco arterial braquicefálico y la arteria carótida común izquierda. Fina calcificación valvular aórtica. Tronco de la arteria pulmonar permeable, de calibre normal. No se observa defectos de llene en el árbol arterial pulmonar compatibles con trombos Corazón de tamaño conservado, con una relación VD/VI < 1. Mínimo derrame pericárdico. Medidas de la aorta: Segmento Medida (mm) Anillo valvular aórtico 24 Porción sinusal 29 x 31 x30 Unión sino-tubular 25 Aorta ascendente proximal 29 Aorta ascendente distal 32 Arco aórtico transverso 29 Arco aórtico distal 24 Istmo 24 Aorta descendente 25 Aorta infradiafragmática 23 Aorta a la altura del tronco celíaco 23 Aorta a la altura de la arteria mesentérica superior 22 Aorta a la altura de las arterias renales 18 Aorta infrarrenal 18 No se identifica adenopatías mediastínicas No se observa derrame pleural . Árbol traqueo-bronquial principal permeable. Finas opacidades en vidrio esmerilado periféricas, bilaterales, en áreas de declive con predomino hacia las base, que podrían estar asociadas al decúbito. No se identifica nódulos pulmonares sospechosos. Esqueleto torácico sin lesiones óseas destructivas.
Impresión diagnóstica: Sin hallazgos significativos.